TC de tórax

Hallazgos:
Dilatación de la porción sinusal de la aorta ascendente hasta 5 cm, sin variación respecto a examen previo. Protésis de la aorta ascendente, de buen calibre y sin evidencias de filtración de medio de contraste. Aparentemente hay tres endoprotésis aórticas, cubriendo desde inmediatamente distal a la emergencia de la arteria carótida izquierda hasta la unión toráco-abdominal. No se observa filtración ni flujo de medio de contraste hacia el falso lumen, en particular las anastomosis interprotésicas no presentan flujo. El falso lumen presenta áreas espontáneamente hiperdensas El diámetro máximo de la aorta alcanza 9 cm. a nivel del tercio medio de la aorta descendente, lo que representa una significativa disminucion respecto a examen previo. La arteria subclavia derecha presenta flap de disección y dilatación aneurismática proximal, que alcanza 20 mm.que no presenta variaciones significativas respecto a examen previo.´ Adecuada permeabilidad de las arterias vertebrales y carótida derecha, y de la carótida izquierda. Origen de la subclavia izquierda se encuentra casi completamente trombosado, con un flujo remanente filiforme, existiendo aparente llene retrógrado a través de la arteria vertebral izquierda. Corazón de tamaño normal. No observo derrame pericárdico. El tronco de la arteria pulmonar se encuentra aumentado de calibre hasta 35 mm. Derrame pleural derecho hipodenso de leve cuantía. Árbol traqueo bronquial principal permeable. Enfisema pulmonar de carácter leve a moderado, de distribución centrolobulillar y predominio en los lóbulos superiores. Bandas atelectásicas en ambas bases pulmonares.

Impresión:
Control de disección aórtica tratada con endoprotésis. No se demuestra filtración de medio de contraste hacia el falso lumen, el cual se ve completamente trombosado, algunos puntos espontáneamente hiperdensos, que pudiera reflejar eventos de resangrado. Respecto a exámenes previos el diámetro total de la aorta ascendente ha disminuido. Disección asociada a un aneurisma de la arteria subclavia derecha proximal, estable. Estenosis crítica del origen de la arteria subclavia izquierda (cubierto por Stent). Leve derrame pleural derecho.